Descripción de hallazgos:
Artefacto de movimiento respiratorio. Vía aérea principal permeable. Atelectasia parcial de los lóbulos superiores, algo mayor a derecha, asociada a presencia de calcificaciones parenquimatosas centrales gruesas y algunas bronquiectasias por tracción, de aspecto secuelar. También hay algunas calcificaciones en el LID. Atelectasia parcial del LID. No se observa nódulos pulmonares sospechosos. Tenues opacidades en vidrio esmerilado centrales en lóbulos superiores. Leve engrosamiento septal en lóbulos superiores. Moderado derrame pleural derecho. Grandes vasos mediastínicos permeables y de calibre conservado. Placas de ateroma mixtas parietales aórticas y en troncos supraaórticos, con ulceración de placa en aorta descendente. Corazón de tamaño normal. Leve aumento de grosor de las paredes del VI. Linfonodos mediastínicos menores de 10 mm, algunos con calcificaciones. Esqueleto torácico sin lesiones sustitutivas. Leve disminución de altura de las plataformas superiores de cuerpos vertebrales dorsales. Calcificación de 10 mm en el cuello vesicular. Disminución de tamaño del riñón izquierdo y pequeño quiste cortical renal izquierdo de 10 mm.

Impresión diagnóstica:
Moderado derrame pleural derecho. Cambios de aspecto secuelar en lóbulos superiores. Ateromatosis aórtica y de troncos supraaórticos. Hipertrofia ventricular izquierda.